Hallazgos:
Tráquea y bronquios principales permeables. Secreciones en el lumen traqueal. En el parénquima pulmonar se observa enfisema paraseptal de predominio en las regiones superiores con bulas de hasta 3.3 cm. de diámetro. No se observan nódulos pulmonares definidos. En el ápice del pulmón derecho se observa un área de ocupación aérea de ubicación periférica, asociado a algunas imágenes lineales que puede corresponder a una lesión cicatricial antigua, ya que se asocia a aumento del tejido adiposo extrapleural. No se observan nódulos pulmonares definidos. Superficies pleurales normales. En el mediastino los grandes vasos presentan configuración y calibre conservado. Ateromatosis aórtica. Corazón de tamaño normal. No se observan linfonodos hiliares o mediastínicos aumentados de tamaño.

Impresión:
Enfisema pulmonar. Foco de ocupación en espacio aéreo en el ápice del pulmón derecho de aspecto cicatricial.